HALLAZGOS:
Arbol traqueo-bronquial principal permeable. No se observa focos de condensación. En el pulmón derecho se observan dos nódulos de 2 mm (imagen 102 , 203 serie 1), sin cambios respecto a estudio previo. Superficies pleurales y pericardio sin alteraciones. Corazón de tamaño normal. Grandes vasos mediastínicos de trayecto y calibre conservado. No se observan linfonodos mediastínicos aumentados de tamaño. Esqueleto torácico con un aumento difuso de su densidad, sin lesiones traumáticas evidentes, sin cambios respecto a estudio previo.

IMPRESIÓN:
Nódulos pulmonares de naturaleza indeterminada, sin cambios. Compromiso esquelético difuso secundario a enfermedad de base, sin cambios tomográficos.